INFORME DE TC DE TÓRAX

HALLAZGOS:
Árbol traqueo-bronquial principal permeable. El compromiso pulmonar caracterizado por reticulo intralobulillar con bronquiolectasias y vidrio esmerilado de distribución al azar (periférica y peribroncovascular) sin gradiente en el eje craneocaudal, asociado a atrapamiento aéreo no presenta cambios significativos. No han aparecido imágenes de condensación ni nódulos sospechosos Corazón de tamaño normal. Calcificaciones del anillo de la válvula mitral. Grandes vasos mediastínicos de trayecto y calibre normales. Calcificaciones parietales de la aorta descendente. No se observan linfonodos mediastínicos mayores de 10 mm. Cambios postquirúrgicos mamarios izquierdos. No hay cambios en la calcificación y el nódulo de 9 mm de la mama izquierda. Esqueleto torácico sin lesiones agresivas. Espondilosis y osteocondrosis dorsal.

IMPRESIÓN:
Enfermedad pulmonar difusa con elementos de fibrosis, con patron sugerente de diagnóstico alternativo a UIP (N. hipersensibilidad / enf pulmonar asociada a enfermedad del tejido conectivo), sin cambios significativos respecto previo.